Tomografía computada de tórax
Hallazgos: Árbol traqueo-bronquial principal permeable. Pulmones adecuadamente insuflados, sin imágenes de condensación. Nódulo en segmento basal lateral del lóbulo inferior derecho que mide 3 mm. Opacidad alargada de aproximadamente 9 mm en lóbulo superior derecho (imagen 84). Nódulo de 3 mm en lóbulo inferior derecho (imagen 171). En comparación a estudio previo los nódulos descritos no han variado, no se observan nuevos nódulos. Superficies pleurales y pericardio sin alteraciones. Corazón de tamaño normal. Defecto de llene periférico en la aurícula izquierda, en la porción más craneal del septo interauricular compatible con trombo adosado, que no era evidente en el estudio previo. Grandes vasos mediastínicos de trayecto y calibre normales. Tronco de la arteria pulmonar mide 25 mm. Placa de ateroma no calcificada en arco aórtico que no determina estenosis significativa. No se observan linfonodos mediastínicos aumentados de tamaño. Esqueleto torácico sin lesiones traumáticas ni infiltrativas evidentes. Tiroides aumentada de tamaño, con múltiples nódulos de hasta 9 mm.
Impresión diagnóstica: Nódulos pulmonares, estables. Trombo en aurícula izquierda. Bocio multinodular.